Descripción de hallazgos:
Vía aérea traqueo bronquial principal permeable. Pulmones insuflados. Se observan nódulos calcificados de 3 y 2 mm, sin cambios respecto a examen previo en lóbulos superiores. No se observan imágenes de condensación. Superficies pleurales y pericárdicas sin alteraciones. Corazón de tamaño normal. Grandes vasos mediastínicos de calibre y trayecto normal. El tronco de la arteria pulmonar mide 21 mm, la aorta ascendente mide 29 mm. No se observan adenopatías mediastínicas mayores a 10 mm. Cambios post quirúrgicos de anastomosis esófago - enteral, sin signos de complicación evaluables en este método. Esqueleto óseo sin alteraciones óseas destructivas.

Impresión:
Nódulos pulmonares benignos, sin cambios respecto a examen previo. Anastomosis esófago enteral.